HALLAZGOS: Árbol traqueo-bronquial principal permeable. Engrosamiento parietal bronquial difuso sin variaciones. Leve enfisema centrolobulillar, sin cambios. Atelectasias subsegmentarias en ambos lóbulos inferiores, en lóbulo medio y segmentos anteriores de ambos lóbulos superiores. Nódulo de 3 mm en el segmento apical del LSD, sin cambios. El nódulo paramediastínico izquierdo parcialmente calcificado no presenta cambios significativos (imagen 75) No se observa focos de condensación. No se observa derrame pleural ni neumotórax. Corazón aumentado de tamaño. Grandes vasos del mediastino de calibre normal. Ateromatosis calcificada aorto-coronaria y en lo vasos supraaórticos. Cambios post quirúrgicos de cirugía de revascularización miocárdica. No se identifica linfonodos hiliares ni mediastínicos aumentados de tamaño. Esqueleto torácico sin evidencia de lesión ósea traumática ni destructiva. Cambios degenerativos de la columna dorso-lumbar.
IMPRESIÓN DIAGNÓSTICA: Examen sin evidencias de diseminación torácica. Leve enfisema pulmonar. Cardiomegalia. Ateromatosis aorto-coronaria y en vasos supraaórticos.